Informe de TC de tórax

Hallazgos:
Adquisición en espiración. Árbol tráqueo bronquial principal permeable. Traqueostomía con extremo a 29 mm de la carina. Pulmones hipoinsuflados. Atelectasias bibasales. Derrame pleural bilateral laminar. Corazón de tamaño conservado. Grandes vasos mediastínicos de trayecto y calibre normales. El tronco de la arteria pulmonar se encuentra dilatado, mide 36 mm. Defecto de llene parcial central de la vena yugular interna derecha. Linfonodos mediastínicos menores de 10 mm. Esqueleto torácico sin alteraciones. Catéteres venosos centrales bilaterales con extremo distal en vena cava superior. Sonda enteral avanzada a abdomen.

Impresión diagnóstica:
Derrame pleural laminar bilateral. Atelectasias bibasales. Trombosis parcial de vena yugular interna derecha. Dilatación del tronco de la arteria pulmonar.